Hallazgos:
Arbol traqueobronquial principal permeable. Finas imágenes lineales en los lóbulos inferiores, língula y lóbulo medio, que pueden corresponder a bandas atelectásicas o lesiones cicatriciales. Gruesas calcificaciones de aspecto residual en el lóbulo medio. Densidades reticulares periféricas en el segmento posterior del lóbulo superior derecho con algunas bronquioloectasias por tracción, compatible con fenómenos de fibrosis. Se asocia un discreto engrosamiento del espacio subpleural a ese nivel. Nódulo de 8.7 mm de diámetro en el segmento apicoposterior del lóbulo superior izquierdo. Nódulo de 3 mm en el segmento basal anteromedial del lóbulo inferior izquierdo. Nódulo de 2 mm en el segmento basal lateral del lóbulo inferior izquierdo. Nódulo de 3 mm en el segmento basal lateral del lóbulo inferior izquierdo en situación subpleural. Nódulo de 3.9 mm en el segmento basal anteromedial del lóbulo inferior izquierdo. Nódulo de 2.9 mm en el segmento basal anteromedial del lóbulo inferior izquierdo. Nódulo de 5.3 mm en el segmento basal posterior del lóbulo inferior derecho. Nódulo de 3 mm en el segmento superior del lóbulo inferior derecho. Placas calcificadas en las paredes aórticas. No se observan linfonodos mediastínicos aumentados de tamaño. Cámaras cardíacas de tamaño dentro de rangos normales. No se observa derrame pericárdico.

Impresión diagnóstica:
Pequeños nódulos pulmonares bilaterales de naturaleza indeterminada.